Tomografía computada de tórax

Hallazgos:
Arbol traqueo-bronquial principal permeable. No se observan imágenes de condensación. En segmento medial del lóbulo medio se identifica imagen irregular asociado a banda parenquimatosa que ejerce ligera atracción sobre la pleura adyacente, de aspecto residual. No se identifican lesiones nodulares de aspecto sospechoso. No se observa derrame pleural. Pericardio sin alteraciones. Corazón de tamaño normal. Como variante anatómica se observa origen de la arteria subclavia derecha en cayado aórtico distal al origen de la arteria subclavia izquierda, con un trayecto retroesofágico. Resto de grandes vasos mediastínicos de calibre y trayecto normales. Calcificaciones parietales aórticas. No se observa linfonodos mediastínicos aumentados de tamaño. Esqueleto torácico sin lesiones óseas de aspecto agresivo.

Impresión:
Estudio sin evidencias de lesiones sugerentes de trastorno linfoproliferativo. Ateromatosis aórtica.